Informe de TC de tórax

Hallazgos:
Examen técnicamente adecuado, con buena opacificación de la arteria pulmonar y sus ramas. No se observan defectos de llene en el árbol arterial pulmonar compatibles con trombos. Tronco de la arteria pulmonar de 26mm de diámetro. Cámaras cardiacas de tamaño conservado, con relación VD/VI < 1. Grandes vasos mediastínicos sin alteraciones. Pericardio sin alteraciones. En ventana pulmonar y de partes blandas se aprecia un engrosamiento pleural nodular, principalmente hacia el aspecto posterior del ápice derecho y a la altura del 6to arco costal posterior izquierdo, a esta altura se identifica una masa de partes blandas, de aspecto neoplásico, que infiltra la 6ta costilla y mide 41mm de eje mayor. Árbol traqueo-bronquial principal permeable. Severo derrame pleural derecho que determina una atelectasia completa del lóbulo inferior. El resto de los lóbulos se encuentran adecuadamente insuflados, sin imágenes de condensación ni nódulos. Se visualizan algunas adenopatías de hasta 11mm de eje menor en localización subcarinal, paratraqueal izquierdo y paraaórtico derecho. Como hallazgo incidental se visualiza un nódulo sólido quístico en el lóbulo tiroideo derecho de 10mm.

Impresión:
Examen sin evidencias de tromboembolismo pulmonar. Engrosamiento pleural nodular bilateral de aspecto neoplásico, asociado a una masa de partes blandas probablemente de origen pleural u óseo, que infiltra el 6to arco costal posterior izquierdo. Severo derrame pleural izquierdo asociado a atelectasia completa del lóbulo inferior. Adenopatías mediastínicas.